TC de tórax
Descripción de hallazgos: Ascenso gástrico por la región posterior y lateral del hemitórax derecho que alcanza hasta la región cervical. En el cuello se observa medio de contraste que se extiende hacia la región clavicular izquierda y también hacia la región superior del mediastino anterior hasta la altura del arco aórtico con burbuja de gas en su espesor. Hay una sonda de drenaje cervical que se encuentra en el área de mayor acumulación de medio de contraste. En el trayecto del ascenso gástrico no se observan colecciones ni alteraciones del tejido adiposo. Contraste en el lúmen gástrico. Derrame pleural bilateral mayor a izquierda. El derrame derecho se observa loculado a la altura del arco aórtico con dos lóculos que alcanzan un espesor de no más de 15 mm. Hay un lóculo en la región apical con un nivel hidroaéreo mide 5 x 3.4 cm. Grandes vasos de calibre normal. Corazón de tamaño normal. No se observa linfonodos mediastínicos aumentados de tamaño. Condensación en ambos lóbulos inferiores asociado a derrame. Leve cantidad de secreciones en el árbol traqueal.
Impresión: Neoplasia de esófago operada. Extravasación de medio de contraste en la región cervical que se extiende por la región clavicular izquierda y levemente hacia el mediastino anterior. Derrame pleural bilateral, loculado a derecha. Discreto neumotórax derecho en relación al derrame.